Informe de TC de tórax

Descripción de hallazgos:
Árbol traqueobronquial principal permeable. Pequeño traqueocele posterolateral derecho a nivel de D3. Secreciones bronquiales. Algunas bronquiectasias arrosariadas bilaterales periféricas. Disminución de volumen y bronquiectasias en el lóbulo medio con algunas bandas atelectásicas a este mismo nivel. No se identifican imágenes de condensación ni nódulos mayores de 4 mm. Escasas opacidades nodulares periféricas centrolobulillares en la mitad inferior de ambos pulmones. Superficies pleurales normales. Corazón de tamaño normal. Ateromatosis coronaria. Grandes vasos mediastínicos de trayecto y calibre normales. Ateromatosis aórtica y de vasos supra-aórticos. No se observan linfonodos mediastínicos aumentados de tamaño. Cambios degenerativos en columna dorsal. Hernia hiatal por deslizamiento.

Impresión:
Sin evidencias de una enfermedad neoplásica en el tórax. Signos inflamatorios bronquiales. Bronquiectasias en el lóbulo medio y algunas bronquiectasias periféricas aen el resto de los lóbulos. Pequeñas opacidades nodulares periféricas que corresponden a impactación mucosa o cambios inflamatorios de la vía aérea distal. Aterosclerosis aórtica y coronaria.